Hallazgos:
Tráquea y bronquios principales permeables. La lesión primaria impresiona corresponder a un nódulo ubicado en el segmento anterior del lóbulo superior izquierdo, que mide en la actualidad 24 mm. Existe un menor grado de engrosamiento y de líquido en el espacio pleural izquierdo, significativamente respecto a estudio previo. Persisten signos de linfangitis a izquierda, caracterizado por engrosamiento de los septos interlobulillares y del intersticio peribronquial, aunque de menor cuantía que en estudio previo; también se han resuelto las áreas de relleno alveolar en este campo pulmonar. Con respecto al compromiso adenopático, se advierte significativa disminución de tamaño, a modo de ejemplo, una adenopatía paratraqueal alta derecha mide 5 mm, y en el estudio anterior medía 8 mm. La adenopatía aortopulmonar mide 5 mm. El campo pulmonar derecho se ve bien expandido y no presenta nódulos o masas. Corazón y vasos de calibre y trayecto normal. Elevación del hemidiafragma izquierdo. No hay derrame pericárdico.

Impresión diagnóstica:
Control de neoplasia pulmonar avanzada, que muestra disminución de tamaño de las adenopatías mediastínicas con respecto al estudio previo, significativa. Han disminuido el engrosamiento y la cantidad de líquido en el espacio pleural izquierdo. Ha disminuido el relleno alveolar del campo pulmonar izquierdo. Persisten signos de linfangitis a izquierda.